Informe de TC de tórax

Hallazgos:
Árbol tráqueo-bronquial principal permeable. Algunas secreciones traqueales y engrosamiento bronquial. Múltiples nódulos de distribución perilinfática, confluentes, sin cambios significativos respecto a exámenes previos, de predominio en lóbulos superiores. Moderado enfisema paraseptal y centrolobulillar, mayor en lóbulos inferiores, con formación de bulas de hasta 5cm. Atelectasias lineales basales. No se observa derrame pleural. Corazón de tamaño normal. Pericardio sin alteraciones. Grandes vasos mediastínicos de trayecto y calibre normal. Esqueleto óseo sin lesiones infiltrativas. Tornillo en cabeza humeral izquierda. Adenopatías subaórtica, paratraqueal baja derecha, subcarinales e hiliares bilaterales calcificadas, sin cambios.

Impresión:
Nódulos pulmonares de distribución perilinfática y adenopatías mediastinínicas, con características de silicosis, sin cambios. Moderado enfisema pulmonar.